Descripción de hallazgos:
Examen técnicamente adecuado, con buena opacificación de la arteria pulmonar y sus ramas. No se observan defectos de llene en el árbol arterial pulmonar compatibles con trombos. Tronco de la arteria pulmonar de 28 mm de diámetro. Cámaras cardiacas de tamaño conservado, con relación VD/VI < 1. Grandes vasos mediastínicos sin alteraciones. Ateromatosis calcificada de aorta, vasos supraaórticos y coronarios Aumento de tamaño de los focos de condensación de ambos lóbulos inferiores, con signos de organización. Mayor extensión de las áreas en vidrio esmerilado panlobares. Adenopatía subcarinal de 14 mm. Superficies pleurales y pericardio sin alteraciones. Árbol traqueo-bronquial principal permeable. Se ha instalado un tubo traqueal. Esqueleto torácico sin lesiones. Espondilosis dorsal. Sonda enteral con extremo distal infradiafragmático. Catéter venoso central yugular derecho con extremo distal en la vena cava superior.

Impresión:
Examen sin evidencias de tromboembolismo pulmonar. Aumento del compromiso pulmonar con mayor extensión y signos de organización